Hallazgos:
Se ha instalado cánula de traquestomía con extremo distal a 38 mm de la carina. Vía aérea central permeable. Han disminuido significativamente las opacidades en vidrio esmerilado del LSD y el LM. Persiste atelectasia actualmente total del LID, con mayor ocupación por contenido endoluminal del árbol bronquial segmentario. Menor extensión de la condensación basal izquierda, actualmente compromete solo segmentos basal posterior y lateral. Enfisema sin cambios. Leve derrame pleural derecho, de menor cuantía. Corazón de tamaño normal. Pericardio sin alteraciones. Grandes vasos mediastínicos de trayecto y calibre conservados. Adenopatías en mediastino sin cambios. Sonda enteral con extremo distal infradiafragmático. Resto del estudio sin nuevos hallazgos.

Impresión:
Atelectasia prácticamente total del lóbulo inferior derecho, con mayor ocupación endoluminal del árbol bronquial segmentario. Menor extensión de la condensación basal izquierda. Significativa disminución de las opacidades en vidrio esmerilado del pulmón derecho. Derrame pleural derecho leve, de menor cuantía. Restos sin cambios significativos.